Tomografía computada de tórax
Descripción de hallazgos: Insuflación pulmonar adecuada. Pequeños nódulos calcificados de aproximadamente 3 mm. de diámetro en el segmento ápico posterior del lóbulo superior izquierdo y segmento basal lateral del lóbulo inferior izquierdo. El árbol tráqueo bronquial principal se observa permeable. Las estructuras vasculares mediastínicas no presentan alteraciones. No se observa linfonodos mediastínicos aumentados de tamaño. Cámaras cardíacas de tamaño normal. Calcificaciones en arterias coronarias. No se observa derrame pleural. No se observa derrame pericárdico.
Impresión: Pequeños nódulos pulmonares calcificados de aspecto benigno. Ateromatosis cálcica y coronaria.